TC de tórax
Hallazgos: Tráquea y bronquios permeables. Parénquima pulmonar sin focos de condensación ni nódulos sospechosos. Opacidades de aspecto atelectásico basal bilateral. Superficies pleurales normales, sin derrame. Grandes vasos del mediastino de trayecto y calibre conservado. La aorta ascendente mide 32 mm y la descendente 28 mm. Escasas placas de ateroma en el cayado aórtico y aorta descendente, sin signos de complicación. Troncos supraaórticos permeables y de calibre conservado. Cambios post cirugía de revascularización miocárdica. Puentes coronarios permeables. Corazón de tamaño normal. Tronco de la arteria pulmonar de calibre conservado. Linfonodos hiliares y mediastínicos de tamaño normal. Cambios degenerativos de columna dorsal. Suturas metálicas esternales.
Impresión diagnóstica: Aterosclerosis aórtica. Cambios post cirugía de revascularización miocárdica.